Tomografía computada de tórax
Hallazgos: Tronco de la arteria pulmonar adecuadamente contrastada y permeable, mide aproximadamente 23 mm. No se observan defectos de llene en sus ramas principales ni segmentarias. Corazón de tamaño normal. No se observan trombos intracavitarios. Árbol traqueobronquial principal permeable y de calibre normal. Pequeño foco de condensación basal posterior izquierdo. Bandas atelectásicas bibasales. Grandes vasos mediastínicos permeables y de calibre normal. No se observan linfonodos mediastínicos aumentados de tamaño. Lesión focal esplénica hipodensa de 9 mm.
Impresión diagnóstica: Examen negativo para TEP. Pequeño foco de condensación basal izquierdo compatible con neumonia.